TC de tórax

Hallazgos:
Árbol tráqueo-bronquial principal permeable. Foco de condensación excavado en el segmento basal posterior del lóbulo inferior derecho con nivel líquido en su interior. En los segmentos pulmonares adyacentes del este lóbulo asi como en el lóbulo medio, se observa focos de condensación satélites de menor tamaño y abundantes densidades centrolobulillares con configuración en “arbol en brote”. Pequeños nodulos centrolobulillares en los lóbulos superiores, uno de ellos con cavitación central (vértice del lóbulo superior derecho). Linfonodos hiliares derechos aumentado de tamaño (2 cm). Linfonodo paratraqueales superiores derechos aumentados de tamaño (el mayor de 12 mm). No se observa derrame pleural. Corazón de tamaño normal. Grandes vasos mediastínicos de trayecto y calibre normal. Calcificaciones parietales en aorta y en arterias coronarias.

Impresión:
Imágenes compatibles con neumonia cavitada con signos de diseminación broncógena. Considerar TBC como primera posibilidad.